Tomografía computada de tórax
Hallazgos: Árbol traqueo-bronquial principal permeable. Pulmones adecuadamente insuflados, sin imágenes de condensación ni nódulos. Superficies pleurales y pericardio sin alteraciones. Corazón de tamaño normal. Grandes vasos mediastínicos de trayecto y calibre normales. No se observan linfonodos mediastínicos aumentados de tamaño. Fractura costales derechas de T5 y T6, no desplazada del arco costal anterior. Resto del esqueleto torácico sin lesiones traumáticas ni destructivas. de Esqueleto torácico sin lesiones.
Impresión: Fracturas costales derechas no desplazada de T5 y T6.